TOMOGRAFÍA COMPUTADA DE TÓRAX

HALLAZGOS:
Examen técnicamente adecuado, con buena opacificación de la arteria pulmonar y sus ramas. Defectos de llene en las ramas de la arteria pulmonar para el lóbulo inferior derecho con extensión a ramas segmentarias y también en ramas para la língula y de los segmentos superior, basal anteromedial y basal lateral del lóbulo inferior izquierdo, estas últimas con defecto central y aumentadas de calibre. Tronco de la arteria pulmonar de 26 mm de diámetro. Aumento de tamaño del la aurícula derecha, con relación VD/VI >1, hallazgo que puede traducir signos de sobrecarga. Grandes vasos mediastínicos de calibre conservado. Ateromatosis parcialmente calcificada del arco aórtico, de la aorta descendente y de los vasos supraaórticos. No se observan linfonodos mediastínicos aumentados de tamaño. Mínimo derrame pleural derecho. Pericardio fino. Árbol traqueo-bronquial principal permeable. Parénquima pulmonar con numerosas opacidades en vidrio esmerilado de predominio en lóbulos superiores asociado a engrosamiento liso de los septos. También se observan pequeños focos de condensación algunos peri broncovasculares en lóbulo medio y periféricos en lóbulos superiores, língula y bases pulmonares. Esqueleto torácico sin lesiones infiltrativas evidentes. Espondilosis multisegmentaria. Glándula tiroides aumentada difusamente de tamaño, con nódulos hipodensos bilaterales y calcificaciones.

IMPRESIÓN:
Tromboembolismo pulmonar lobar inferior derecho y segmentario bilateral de aspecto agudo, con algunos signos sugerentes sobrecarga ventricular derecha. Opacidades en vidrio esmerilado asociado a engrosamiento septal como signos de congestión pulmonar. Los pequeños focos de condensación bilaterales también impresionan de aspecto congestivo. Parece menos posible origen inflamatorio infeccioso. Ateromatosis aórtica y de vasos supraaórticos. Bocio multinodular.